Informe de TC de tórax

Hallazgos:
Árbol traqueobronquial principal permeable. Parénquima pulmonar sin imágenes de condensación ni nódulos sospechosos. Imagen paracisural derecha con aspecto de linfonodo típico. Superficies pleurales y pericardio sin alteraciones. Corazón de tamaño normal. Grandes vasos mediastínicos de trayecto y calibre normales. No se observa linfonodos mediastínicos aumentados de tamaño. Sin lesiones óseas traumáticas ni destructivas.

Impresión:
Examen sin hallazgos patológicos.